Tomografía computada de tórax

Hallazgos:
Árbol traqueo-bronquial principal permeable. No se identifican imágenes de condensación ni nódulos. Superficies pleurales y pericardio sin alteraciones. Corazón de tamaño normal. Grandes vasos mediastínicos de trayecto y calibre normales. No se observan linfonodos mediastínicos aumentados de tamaño. No se observa lesiones infiltrativas evidentes. Lesión redondeada de bordes escleróticos bien definidos en octavo arco costal anterior derecho, sin cambios. Espondilosis dorsal. Reservorio de quimioterapia en región pectoral derecha, con su extremo disal en vena cava superior.

Impresión diagnóstica:
Examen sin cambios respecto a estudio previo.